TC de tórax

Hallazgos:
Árbol tráqueo-bronquial principal permeable. Grandes vasos mediastínicos de trayecto y calibre normal. Pulmones bien insuflados, sin sombras de condensación. Nódulo de 6mm en segmento anterior basal del lóbulo inferior derecho. No se observa derrame pleural. Se observa lobulación del hemidiafragma derecho. No se observa linfonodos mediastínicos aumentados de tamaño. Corazón de tamaño normal.

Impresión:
Nódulo pulmonar en segmento anterior basal del lóbulo inferior derecha, de naturaleza indeterminada.